Tomografía computada de tórax
Antecedentes: Obs tromboembolismo pulmonar.
Descripción de hallazgos: Tubo traqueal bien situado. En el territorio vascular no se observan defectos de llene que sugieran trombos. El tronco de la arteria pulmonar mide 32 mm. Corazón aumentado de tamaño, con relación VD - VI menor de 1. No se observan trombos intracavitarios. Aorta de trayecto y calibre conservado. Placas de ateroma parietales. Linfonodos mediastínicos e hiliares sin variaciones. Leve derrame pleural y atelectasias basales bilaterales. Osteopenia difusa. Lesiones óseas descritas previamente sin cambios significativos.
Impresión diagnóstica: Examen sin evidencia de tromboembolismo pulmonar.